Tomografía computada de tórax
Hallazgos: Árbol traqueo-bronquial principal permeable, con tubo traqueal, bien posicionado. Compromiso pulmonar difuso caracterizado por bronquiectasias por tracción, asociadas áreas de retículo de predominio basal y periférico y disminución del volumen pulmonar. Actualmente los focos de relleno alveolar, corresponden predominantemente a áreas de vidrio esmerilado parcheado, mal definidas, de predominio en lóbulos superiores y medio, asociado a pequeños focos de condensación bilaterales de distribución peribronncovascular y periférica, los mayores ubicados en el segmento basal posterior de ambos lóbulos inferiores, sin cambios significativos con respecto a estudio previo del 18/03/15. Leve derrame pleural bilateral, de discreta menor cuantía y atelectasias segmentarias de ambos lóbulos inferiores. Corazón de tamaño normal. No se observa derrame pericárdico Ateromatosis coronaria. Aumento de calibre de la arteria pulmonar, mide34 mm. Resto de los grandes vasos mediastínicos de trayecto y calibre normales. Ateromatosis aortica. No se observan linfonodos mediastínicos aumentados de tamaño. Esqueleto torácico sin lesiones infiltrativas evidentes. Fracturas costales derechas no desplazadas. Cambios degenerativos a nivel de la columna dorsal. Sonda enteral, con extremo distal en yeyuno proximal. Vía venosa subclavia izquierda, con extremo distal insinuado en tronco braquiocefálico ipsilateral.
Impresión: Leve derrame pleural bilateral, de leve menor cuantía que en estudio previo. Resto del examen sin cambios.